TOMOGRAFÍA COMPUTADA DE TÓRAX

HALLAZGOS:
Árbol tráqueo-bronquial principal permeable. Opacidades en vidrio esmerilado bilaterales, de predominio periférico y basal. No se observan nódulos sospechosos. Superficies pleurales y pericardio sin alteraciones. No se observa derrame pleural. Corazón de tamaño normal. No se observa derrame pericárdico. Grandes vasos mediastínicos de trayecto y calibre normal. Múltiples linfonodos mediastínicos prominentes, ninguno de ellos mayores a 10 mm. Hemangioma del cuerpo vertebral de 12. Aumento de tamaño tiroideo, con una calcificación en el lóbulo derecho.

IMPRESIÓN:
Hallazgos altamente sospechosos de neumonía COVID-19 - Patrón típico. Bocio difuso.